DESCRIPCIÓN DE HALLAZGOS: Examen técnicamente adecuado, con buena opacificación de la arteria pulmonar y sus ramas principales hasta nivel segmentario.No se observan defectos de llene en el árbol arterial pulmonar compatibles con trombos. Tronco de la arteria pulmonar de 24 mm de diámetro. Cámaras cardiacas de tamaño conservado, con relación VD/VI < 1. Grandes vasos mediastínicos sin alteraciones. Tercio proximal de la arteria subclavia izquierda con placa ateromatosa mixta, que disminuye menos de un 30% el lumen del vaso. Adenopatía subcarinal de 24mm de diámetro menor. No se observa derrame pleural, ni otras lesiones pleurales. Pericardio sin alteraciones. Árbol traqueo-bronquial principal permeable. Han aparecido en ambos campos pulmonares masas sólidas con centro hipodenso en lóbulos superiores de hasta 65mm de diámetro a derecha y 49mm a izquierda. En el lóbulo medio segmento lateral, una masa polilobulada de 32mm.En el receso costovertebral izquierdo, en relación al aspecto inferior de la língula, se identifica una masa pleuro-pulmonar que contacta pericardio, de 61 x 95 x 66mm en sus ejes transverso, anteroposterior y longitudinal respectivamente, ausente en estudio previo. Esqueleto torácico sin lesiones traumáticas ni infiltrativas evidentes.
IMPRESIÓN: Examen sin evidencias de tromboembolismo pulmonar. Masas pulmonares bilaterales y pleuropulmonar basal izquierda de aspecto neoplásico. Adenopatía subcarinal. Ateromatosis subclavia izquierda.